Hallazgos: La raíz aórtica mide aproximadamente 2,9 cm a nivel del anillo, 3,5 cm a nivel sinusal y 3 cm a nivel de la unión sinotubular. La aorta ascendente mide 3 cm en su tercio medio y 3 cm a nivel de la emergencia del tronco arterial braquiocefálico derecho. Gruesas calcificaciones en el plano de la válvula aórtica. Escasas placas calcificadas en las paredes del arco aórtico y aorta descendente. No se observa placas ateromatosas en aorta ascendente. Las arterias coronarias nacen de sus senos respectivos. Cámaras cardiacas discretamente aumentadas de tamaño. El tronco de la arteria pulmonar se observa discretamente dilatado (3,2 cm). Lesiones de aspecto cicatricial en el segmento apical del lóbulo superior derecho. Aumento de grosor del intersticio axial y periférico en ambos pulmones más evidente en los lóbulos inferiores. Tapones mucosos en el bronquio del lóbulo medio y bronquio segmentario basal posterior del lóbulo inferior derecho. Derrame pleural laminar bilateral.